Informe de TC de tórax
Hallazgos: Vía aérea principal permeable. Pulmones poco insuflados. Múltiples focos de condensación y vidrio esmerilado en todos los lóbulos pulmonares, de predominio periférico y basal, algunas con patrón perilobulillar. No identifico nódulos sospechosos en estas condiciones. No identifico derrame pleural ni neumotórax. Corazón de tamaño normal. No se identifica derrame pericárdico. Tronco de la arteria pulmonar de 31 mm. Resto de los grandes vasos mediastínicos de trayecto y calibre normales. Tenues calcificaciones parietales de la aórtica. Adenopatías hiliar izquierda de 12 mm y mediatínicas paratraqueales bilaterales, paraaórtica y retroaórticas. No se identifica lesiones óseas traumáticas ni destructivas.
Impresión: Sugerente de neumonía viral con patrón típico de COVID 19. Adenopatías hiliares y mediastínicas. Dilatación del tronco de la arteria pulmonar.